TC DE TÓRAX

HALLAZGOS:
Examen técnicamente adecuado, con buena opacificación de la arteria pulmonar y sus ramas. Defecto de llene hipodenso central de la rama arterial subsegmentaria del lóbulo medio y de rama subsegmentaria basal lateral del LID. Tronco de la arteria pulmonar de calibre normal ( 28 mm de diámetro). Cámaras cardiacas de tamaño conservado, con relación VD/VI < 1. Grandes vasos mediastínicos de trayecto conservado. Leve dilatación de la aorta ascendente de 41 mm de diámetro. Ateromatosis de arterias coronarias y aorta. Adenopatías cervicales bajas izquierdas de hasta 15 mm. Adenopatías preivasculares de hasta 11 mm. Superficies pleurales y pericardio sin alteraciones. Árbol traqueo-bronquial principal permeable. No se observan focos de condensación. Opacidades reticulares periféricas, sin un claro predominio, asociado a opacidades difusas en vidrio esmerilado, sin cambios significativos. Nódulo sólido de 6 mm en el segmento anterior del lóbulo superior derecho (Imagen 146), sin cambios. Nódulo sólido de 11 mm en el segmento anterior del LSI (imagen 113). Ha aumentado de tamaño con respecto a examen previo. Esqueleto torácico sin lesiones.

IMPRESIÓN:
Tromboembolismo pulmonar agudo de ramas subsegmentarias del lóbulo medio y basal lateral del LID , sin signos de sobrecarga ventricular. Enfermedad pulmonar intersticial difusa con elementos de fibrosis, sin cambios. Nódulo pulmonar del LSI sospechoso (aumento de tamaño). Leve dilatación de la aorta ascendente. Adenopatías cervicales bajas y mediastínicas. Ateromatosis aorto-coronaria.